TOMOGRAFÍA COMPUTADA DE TÓRAX

HALLAZGOS:
Árbol traqueo bronquial principal permeable. Pulmones adecuadamente insuflados, sin imágenes de condensación. Incontables nódulos pulmonares bilaterales con distribución al azar de hasta 21 mm, algunos con cavitación central, sugerente de implantes secundarios. Corazón de tamaño normal. Grandes vasos mediastínicos de trayecto y calibre normales. Algunas placas de ateroma calcificadas en aorta y sus ramas principales. Adenopatia de 10 mm paratraqueal inferior derecha. No se observan lesiones en el esqueleto torácico de aspecto agresivo. Pequeño nódulo parcialmente calcificado en el lóbulo izquierdo tiroideo de 10 mm.

IMPRESIÓN DIAGNÓSTICA:
Múltiples nódulos pulmonares bilaterales, sugerente de implantes secundarios. Adenopatia mediastínica. Leve ateromatosis cálcica aórtica, coronaria y de ramas supraorticas. Nódulo tiroideo izquierdo. INFORME PACIENTE PROTOCOLO SEGÚN RECIST V 1.1 LESIONES TARGET Nº Órgano Subsitio Medidas (mm) 1 PULMON LID img 74 22 2 PULMON LSI img 37 19 Sumatoria Total 41 LESIONES NO TARGET Nº Órgano Subsitio 1 Pulmon Bilateral Presente Ä 2 mediastino Grupo 4D presente